Tomografía computada de tórax
Hallazgos: Exámene limitado en su interpretación especialmente arterias subsegmentarias debido a artefactos de movimiento. En estas condiciones no se observan defectos de llene en la vascularización pulmonar que sugieran tromboembolismo. El tronco de la arteria pulmonar es de 3.1 cm. La relación ventrículo derecho-ventrículo izquierdo es menor de 1. En el parénquima se observan múltiples nódulos bilaterales, de distintos tamaños y distribuidos al azar compatible con metástasis. Se mide uno de ellos en el segmento ápico posterior del lóbulo superior derecho de 1.5 cm. A izquierda se mide dos nódulos ubicados en el segmento antero-medial del lóbulo inferior de 1.8 y 1.2 cm. de diámetro. Engrosamiento peribronco vascular bilateral de predominio en las regiones centrales que se asocia también a leve engrosamiento septal especialmente en el lóbulo superior derecho, que plantea el diagnóstico diferencial de una insuficiencia cardíaca v/s linfangitis. Corazón levemente aumentado de tamaño a expensas de las cavidades izquierdas. Moderado derrame pleural bilateral. Ateromatosis aórtica y de arterias coronarias. Linfonodos mediastínicos aumentados de tamaño de hasta 1.2 cm. de diámetro.
Impresión: Examen negativo para tromboembolismo pulmonar. Múltiples nódulos pulmonares bilaterales compatibles con metástasis. Engrosamiento de paredes bronquiales y septos visibles descritos plantean el diagnóstico diferencial de una linfangitis carcinomatosa v/s edema pulmonar. Ateromatosis aórtica y de arterias coronarias.